Informe de TC de tórax

Descripción de hallazgos:
Se obtuvo buena representación del tronco y las ramas de la arteria pulmonar. No se observan defectos de llenado sugerentes de trombos. Calibre del tronco de la arteria pulmonar aumentado de tamaño alcanza 3,4 cm. La relación entre el diámetro del ventrículo derecho y el ventrículo izquierdo es menor a 1. Leve derrame pericárdico. No se observa derrame pleural. A nivel del parénquima pulmonar no observo focos de condensación. El calibre de las arterias bronquiales se encuentra dentro de lo normal.

Impresión:
Examen negativo para TEP. Algunos signos de hipertensión pulmonar. Leve derrame pericardico. /addendum 2/14/2011 Addendum escrito por: Addendum: A petición de médico tratante se adjunta reconstrucción de la vía aérea, demostrándose una zona de estenosis en tráquea proximal a 6 cm de las cuerdas vocales y 7,5 cm de la carina. La zona de estenosis tiene una extensión de aproximadamente 1 cm y un calibre de 7 mm en el eje transverso y anteroposterior.